Descripción de hallazgos:
Árbol tráqueo-bronquial principal permeable. Grandes vasos mediastínicos de trayecto y calibre normal. Tronco de la arteria pulmonar de 27 mm. Pulmones bien insuflados. Enfermedad pulmonar difusa con patron de opacidades en vidrio esmerilado y reticulo intralobulillar. Se asocia a signos de fibrosis caracterizado por la presencia de bronquiolectasias por tracción. No se observa panal. reticulares finas, bronquiolectasias por tracción,. La distribución en el plano axial es predominantemente periférica y no hay predominio en el eje cefalocaudal, con respeto de los senos costofrenicos posteriores. Tres nódulos pulmonares sólidos de 4 mm, uno en segmento basal posterior del lóbulo inferior derecho, otro en segmento medial de lóbulo medio y otro en segmento superior del lóbulo inferior derecho. Un nódulo pulmonar de 3 mm, sólido en segmento anterior de lóbulo superior izquierdo. No se observa derrame pleural. No se observa linfonodos mediastínicos aumentados de tamaño. Corazón de tamaño normal.

Impresión:
Enfermedad pulmonar difusa, con elementos de fibrosis. Por su características puede corresponder a NSIP fibrosa o patrón atipico de UIP. Nódulos pulmonares sólidos de 3 y 4 mm en los segmentos descritos, de naturaleza indeterminada.